TOMOGRAFÍA COMPUTADA DE TÓRAX

HALLAZGOS:
Examen técnicamente adecuado, con buena opacificación de la arteria pulmonar y sus ramas. No se observan defectos de llene en el árbol arterial pulmonar compatibles con trombos. Tronco de la arteria pulmonar de 24 mm de diámetro. Cámaras cardiacas de tamaño conservado, con relación VD/VI < 1. Pericardio sin alteraciones. Grandes vasos mediastínicos sin alteraciones. Aparición de gran masa mediastínica posterior lateralizada a derecha, de hasta 96 mm, sólido-quística que se relaciona hacia lateral con la pleura y parénquima pulmonar derechos, hacia anterior a vena cava inferior y la aurícula derecha, hacia anteromedial con la aurícula izquierda, hacia medial con el esófago y la aorta descendente, hacia posterior con los cuerpos vertebrales dorsales, y hacia caudal con el hemidiafragma derecho. No se identifican claros planos de clivaje grasos entre la masa y las estructuras antes mencionadas, sin evidente infiltración de las mismas. No se observan linfonodos mediastínicos aumentados de tamaño. Leve derrame pleural derecho que impresiona loculado. Árbol traqueo-bronquial principal permeable. Pulmones sin imágenes de condensación. Ya no se visualizan los nódulos sólidos bilaterales descritos en estudio previo, excepto en el ubicado en el segmento basal posterior del LII que antes medía 11 mm y actualmente mide 4 mm de diámetro. Cambios postquirúrgicos en la língula donde se ubicada nódulo pulmonar de 5 mm, con histología compatible con metástasis del leiomiosarcoma. Atelectasias subsegmentarias pasivas en relación a la masa descrita. Reservorio de quimioterapia pectoral derecho con extremo distal en vena cava superior. Esqueleto torácico sin lesiones.

IMPRESIÓN:
Examen sin evidencias de tromboembolismo pulmonar. Aparición de gran masa mediastínica posterior derecha, según lo descrito, que dado los antecedentes con primera posibilidad puede corresponder a una metástasis de primario conocido. Desaparición y disminución de tamaño de los nódulos pulmonares bilaterales de aspecto metastásicos conocidos, lo que puede estar en contexto de tratamiento con quimioterapia. Leve derrame pleural derecho, de aspecto loculado. Atelectasias subsegmentarias derechas pasivas.